TC de tórax

Descripción de hallazgos:
Tráquea y bronquios principales permeables. Granuloma calcificado en el lóbulo superior izquierdo. No se observan otras imágenes nodulares pulmonares. En la región pleural derecha se observa un aparente engrosamiento pleural que corresponde a tejido adiposo bajo la pleura parietal, sin engrosamientos nodulares definidos a este nivel. No se observa derrame pleural. Grandes vasos de configuración y calibre normal. Ateromatosis aórtica. Corazón de tamaño conservado. Linfonodos hiliares y mediastínicos de tamaño normal.

Impresión:
Granuloma calcificado en el lóbulo superior izquierdo. Pequeña área de engrosamiento subpleural derecho correspondiente a tejido adiposo, que impresiona estar en relación con la opacidad nodular visible en radiografía.